Informe de TC de tórax
Hallazgos: Tráquea y bronquios principales permeables. No se observan focos de condensación ni nódulos pulmonares sospechosos. Derrame pleural derecho leve. Corazón de tamaño normal. Tronco pulmonar mide 30 mm de diámetro. Aorta torácica de calibre normal ,con pequeñas placas ateromatosas calcificadas, también en vasos supraaórticos. Linfonodo paratraqueal derecho levemente aumentado de tamaño, mide 11 mm. Esqueleto torácico sin lesiones traumáticas ni destructivas. Calcificación del ligamento longitudinal anterior. Fracturas de los arcos posteriores de la 11ª y 12ª costilla izquierda y apófisis transversa de L1 con signos de consolidación en evolución. Tiroides aumentada de tamaño, con nódulo tiroideo derecho de 12 mm. Pequeña hernia hiatal por deslizamiento.
Impresión diagnóstica: Mínimo derrame pleural derecho. Fracturas costales izquierdas y de la apófisis transversa de L1 con signos de consolidación en evolución.